Descripción de hallazgos: Insuflación pulmonar adecuada. Árbol traqueo bronquial principal permeable. Nódulo de 2.6 mm en el segmento anterior del lóbulo superior derecho. Pequeño nódulo calcificado de 2 mm de diámetro en el segmento lingular superior. Las estructuras vasculares mediastínicas no presentan alteraciones. Importante distensión del esófago con una zona de aumento de grosor concéntrico de su pared en un segmento de aproximadamente 3.1 cm. Esta lesión se ubica aproximadamente a la altura de la carina. Placas calcificadas en las paredes aórticas. No se observa derrame pleural. Adenopatías paraesofágicas, de 1.3 cm de diámetro y otra de 11 mm de diámetro. También se observa imagen de adenopatía en el ligamento gastrohepático, de aproximadamente 2.3 cm de diámetro.
Impresión diagnóstica: Lesión estenosante del tercio medio del esófago de aspecto neoplásico. Pequeño nódulo pulmonar de naturaleza indeterminada en el lóbulo superior derecho. Adenopatías paraesofágicas y del ligamento gastrohepático.